TC DE TÓRAX
HALLAZGOS: Árbol traqueo-bronquial principal permeable. No se observan imágenes de condensación Nódulos parcialmente calcificados en el segmento anterior del LSI y língula, de 18 y 12 mm respectivamente, asociados a bandas atelectásicas de aspecto cicatricial. Superficies pleurales y pericardio sin alteraciones. Corazón de tamaño normal. Grandes vasos mediastínicos de trayecto y calibre normales. No se observan linfonodos mediastínicos aumentados de tamaño. Esqueleto torácico sin lesiones traumáticas ni infiltrativas evidentes.
IMPRESIÓN: Nódulos calcificados de aspecto benigno asociados a cambios de aspecto cicatricial en el lóbulo superior izquierdo.